Descripción de hallazgos: Árbol traqueo-bronquial principal permeable. No se observan imágenes de condensación. Numerosos pequeños nódulos pulmonares sólidos bilaterales de entre 2 y 5 mm (por ejemplo en lóbulo superior derecho imágenes 35, 65, 106, en lóbulo medio imagen 160, en lóbulo inferior derecho imágenes 120, 124, 127, 140, en lóbulo superior derecho imágenes 104 y 106, en língula imagen 125 y en lóbulo inferior izquierdo imagen 120). Pericardio fino. Superficies pleurales sin alteraciones. Grandes vasos mediastínicos de calibre conservado. Corazón de tamaño normal. Adenopatías paracardíaca derecha de 6 mm y retrocrurales derechas de hasta 11 mm. Adenopatías cervicales inferiores izquierdas, con una de gran tamaño que mide 25 mm que desplaza la vena yugular y carótida común izquierdas. Adenopatías axilares izquierdas de hasta 18 mm. Esqueleto torácico sin lesiones agresivas evidentes.
Impresión: Nódulos pulmonares de naturaleza indeterminada. Numerosas adenopatías cervicales bajas y axilares izquierdas, y paracardíaca y retrocrurales derechas.